TC DE TÓRAX

HALLAZGOS:
Tráquea y bronquios principales permeables, de calibre normal. Pulmones adecuadamente insuflados. Sin condensación, nódulos sospechosos, derrame pleural ni neumotórax. No se observa linfonodos mediastínicos mayores de 10 mm. Corazón de tamaño normal. Relación VD/VI = 1. No se identifica desplazamiento evidente del septum interventricular. Sin derrame pericárdico. Grandes vasos mediastínicos de trayecto y calibre normal. Incidentalmente se evidencia de defectos de lleno compatibles con trombos de aspecto agudo en la rama para el segmento anterior del lóbulo superior derecho y en ramas para segmentos basales posterior y anterior del lóbulo inferior derecho. Esqueleto torácico sin lesiones infiltrativas ni traumáticas evidentes.

IMPRESIÓN:
Tromboembolismo pulmonar en ramas para el lóbulo superior e inferior derechos, sin signos categóricos de sobrecarga del VD.